Informe de TC de tórax

Descripción de hallazgos:
Arbol traqueobronquial principal permeable. No se observan focos de condensación. Persiste mínimo enfisema centrolobulillar y paraseptal bilateral. En la actualidad se observa disminución en número y tamaño de opacidades en vidrio esmerilado presentes en los segmentos basales posteriores, basal medial derecho y basal antero-medial izquierdo. Hay tenue engrosamiento septos interlobulillares. El nódulo de mayor tamaño visualizado en estudio previo en el segmento basal posterior derecho no se visible. No se observa aparición de otros nódulos. No se observa derrame pleural ni neumotórax. Grandes vasos mediastínicos de trayecto y calibre normales. Corazón de tamaño normal. Linfonodos mediastínico de morfología y tamaño normal. Nódulo tiroideo izquierdo sin cambios.

Impresión:
Control opacidades nodulares bibasales y en vidrio esmerilado que muestra disminución en tamaño y número con desaparición algunos de ellos. Con mayor probabilidad correspondían a cambios inflamatorios.